Hallazgos: Árbol traqueo-bronquial principal permeable. No se observa foco de condensación ni nódulos sospechosos. Leve enfisema centrolobulillar. Bandas atelectásicas subsegmentarias en lóbulo medio, língula y lóbulos inferiores. No se observa derrame pleural ni pericárdico. Corazón de tamaño normal. Marcapasos bicameral en región pectoral izquierda con extremo de electrodos en aurícula y ventrícul derechos. Leve dilatación del tronco principal de la arteria pulmonar, mide 31 mm. Resto de los grandes vasos mediastínicos de calibre conservado. Linfonodos mediastínicos e hiliares calcificados. No se identifican linfonodos mediastínicos mayores de 10 mm. Esqueleto torácico sin lesiones óseas destructivas. Cambio degenerativos en columna dorsolumbar. Pequeño nódulo tiroideo izquierdo de 8 mm.
Impresión diagnóstica: Leve enfisema centrolobulillar. Dilatación del tronco arteria pulmonar. Pequeño nódulo tiroideo izquierdo de 8 mm.